TC de tórax

Descripción de hallazgos:
Árbol traqueo-bronquial principal permeable. Bronquiectasias cilíndricas leves en lóbulos inferiores y lóbulo medio. Pulmones sin imágenes de condensación ni nódulos sospechosos. Pequeño nódulo calcificado basal izquierdo, benigno. Superficies pleurales y pericardio sin alteraciones. Corazón de tamaño normal. Calcificaciones en arterias coronarias. Grandes vasos mediastínicos de trayecto y calibre normales. Placas ateromatosas calcificadas aórticas. No se observa linfonodos mediastínicos aumentados de tamaño. Esqueleto torácico sin lesiones traumáticas ni infiltrativas evidentes. Tiroides aumentada de tamaño, con un nódulo izquierdo hipodenso de 11 mm con una calcificación excéntrica. Pequeña calcificación tiroidea derecha. Marcapaso en región pectoral izquierda con electrodo en ventrículo derecho.

Impresión:
Algunas bronquiectasias bilaterales. Ateromatosis aórtica y coronaria. Bocio y nódulo tiroideo izquierdo.